TC de tórax

Descripción de hallazgos:
Árbol traqueo-bronquial principal permeable. Tubo traqueal de ubicación baja, con extremo distal a nivel de la carina. Bandas atelectásicas posteriores y atelectasias pasivas bibasales. No se observan imágenes de condensación ni nódulos. Leve derrame pleural bilateral, mayor a izquierda. Mínimo neumotórax apical derecho. Superficies pleurales y pericardio sin alteraciones. Corazón de tamaño normal. Grandes vasos mediastínicos de trayecto y calibre normales. Catéter yugular derecho con extremo distal en aurícula derecha. No se observan linfonodos mediastínicos aumentados de tamaño. Leve aumento de volumen y densidad en tejido adiposo de región cervical baja derecha, parcialmente visualizada, asociado a leve enfisema de partes blandas. Esqueleto torácico sin lesiones evidentes.

Impresión:
Leve derrame pleural bilateral, mayor a izquierda, asociado a atelectasias subsegmentarias bibasales. Mínimo neumotórax derecho. Los hallazgos en la región cervical baja derecha pueden estar en contexto de pequeño hematoma post-punción.